TC DE TÓRAX

HALLAZGOS:
Tráquea y bronquios principales permeables. Pulmones adecuadamente insuflados, no se observa condensaciones. Nódulo yuxtapleural de 3 mm a segmento anterior del lóbulo superior derecho, con características de linfonodo (imagen 102). Nódulo sólido calcificado en ápice lóbulo superior izquierdo, benigno. No se identifica nódulos mayores de 5 mm. Quiste subpleural pulmonar aislado en el lóbulo inferior izquierdo, inespecífico. Superficies pleurales sin engrosamiento, sin derrame. Linfonodos mediastínicos menores de 10 mm. Grandes vasos intratorácicos, de calibre y trayecto normal. Placas ateroma parcialmente calcificadas en cayado aórtico, troncos supraaórticos y aorta descendente. Tronco de arteria pulmonar conservado, mide 22 mm. Corazón aumentado de tamaño a expensas de cámaras izquierdas. Aumento de grosor de las paredes del VI. Calcificaciones coronarias. Esqueleto torácico sin lesiones infiltrativas.

IMPRESIÓN:
Examen sin signos de diseminación intratorácica actual. Ateromatosis aortocoronaria. Cardiomegalia e hipertrofia ventricular izquierda.